TC DE TÓRAX

HALLAZGOS:
Árbol traqueobronquial principal permeable. No se observan focos de condensación. Trazas de enfisema centroacinar. Nódulo sólido de 3 mm apical derecho (71), 4 mm anterior del LSI (129) y 4 mm lingular inferior (175). Nódulo subpleural de 5 mm en segmento basal posterior de LID (230). Nódulos sólidos subpleurales bilaterales y pericisural izquierdo, de morfología poligonal, con características de linfonodos intrapulmonares. Nódulo calcificado de 4 mm apicoposterior izquierdo, benigno. Corazón de tamaño normal. Pericardio sin alteraciones. Grandes vasos mediastínicos de trayecto y calibre normal. Placas calcificadas de aorta y en subclavia derecha. No se observan linfonodos mediastínicos aumentados de tamaño. Esqueleto torácico sin lesiones de aspecto agresivo. Lesión hipodensa hepática de 15 mm.

IMPRESIÓN DIAGNÓSTICA:
Nódulos pulmonares bilaterales de aspecto benigno (Lung-RADS 2). Leve enfisema pulmonar. Ateromatosis aórtica y supraaórtica. Lesión focal hepática indeterminada.